INFORME DE TC DE TÓRAX

HALLAZGOS:
Masa del lóbulo inferior izquierdo cavitada de pared engrosada con centro hipodenso y nivel hidroaéreo, que mide aproximadamente 6 x 7 x 8 cms, la cual comprime casi completamente el bronquio del lóbulo inferior ipsilateral, erosiona desde el 9° al 12° cuerpo vertebral y desde el 10° al 12° arcos costales posterior izquierdo. Condensaciones múltiples periféricas en todos los lóbulos. Focos con patrón en vidrio esmerilado, opacidades reticulares y bronquiectasias por tracción bilaterales de predominio subpleural basal. Árbol tráqueo-bronquial con contenido mucoso a derecha Enfisema centrolobulillar que predomina en lóbulos superiores. Adenopatías de los espacios prevascular, ventana aortopulmonar, paraaórtica izquierda, hiliares izquierdas, algunas con centro hipodenso. Grandes vasos mediastínicos de trayecto y calibre normal. Corazón de tamaño normal. Lesión nodular hipodensa del lóbulo hepático izquierdo de 10 mm.

IMPRESIÓN DIAGNÓSTICA:
Masa cavitada del lóbulo inferior izquierdo , inespecífica, podría ser de etiología neoplásica, observando compromiso regional de aspecto agresivo. Adenopatías hiliares y mediastínicas. Condensaciones multifocales bilaterales. Enfermedad pulmonar difusa fibrótica con patron no UIP. Enfisema pulmonar. Leve derrame pleural izquierdo.